Descripción de hallazgos: Tráquea y bronquios de calibre normal, permeables. Nódulos de 4 mm (imagen 182 y 201) en el lóbulo inferior izquierdo. Nódulo subcisural en lóbulo medio (imagen 190) que posiblemente corresponda a un linfonodo intrapulmonar. Finas bandas atelectásicas bibasales. Superficies pleurales y pericardio sin alteraciones. Corazón de tamaño normal. Calcificaciones coronarias y en el plano de la válvula aórtica. Grandes vasos mediastínicos permeables y de calibre conservado. Placas ateromatosas parcialmente calcificadas aórticas y de vasos supraaórticos. No se identifican adenopatías mediastínicas. Leve dilatación esofágica con contenido líquido. Pequeña hernia hiatal por deslizamiento. No se identifican lesiones óseas destructivas en el esqueleto torácico. Leves cambios degenerativos de la columna dorsal. Nódulo tiroideo derecho de 6 mm.
Impresión: Nódulos pulmonares de naturaleza indeterminada en lóbulo inferior izquierdo. Ateromatosis aortocoronaria y de vasos supraaórticos. Pequeña hernia hiatal. Nódulo tiroideo derecho.